Tomografía computada de tórax

Descripción de hallazgos:
Se logra adecuado contraste a nivel de arteria pulmonar y sus ramas segmentarias. No se identifican defectos de llene endoluminales compatibles con trombos. Arteria pulmonar de calibre normal, mide hasta 28mm de diámetro máximo. La relación ventrículo derecho - ventrículo izquierdo es menor a 1 y no se observa desviación del tabique interventricular hacia la izquierda. Aorta toráxica y troncos arteriales supra aórticos de calibre normales y permeables. Corazón de tamaño normal, sin derrame pericardico. Árbol tráqueo-bronquial principal de calibre normal y permeable. Pulmones bien insuflados, sin condensaciones. Nódulo de 3mm en el segmento lateral del lóbulo medio. No hay derrame pleural ni neumotórax. No se observa linfonodos mediastínicos mayores a 10mm.

Impresión diagnóstica:
Examen negativo para tromboembolismo pulmonar actual. Nódulo pulmonar de naturaleza indeterminada.